TC de tórax
Antecedentes clínicos: Obs enfermedad pulmonar intersticial.
Hallazgos: Tráquea y bronquios permeables. Parénquima sin focos de condensación o nódulos mayores de 5 mm. Aorta torácica de calibre conservado. Arteria pulmonar de calibre normal. Corazón normal. Linfonodos hiliares y mediastínicos de tamaño normal. Esófago sin lesiones. Cambios degenerativos de columna dorsal. Pared torácica normal.
Impresión: Sin hallazgos sugerentes de enfermedad intersticial.